Tomografía computada de tórax
Hallazgos: Árbol traqueo-bronquial principal permeable. Bronquiectasias cilíndricas en lóbulo medio, língula y segmentos basales de lóbulos inferiores. En algunas de estas zonas se asocian a signos sugerentes de fibrosis con opacidades reticulares periféricas, bronquioloectasias por tracción y bandas parenquimatosas, de distribución parcheada y con leve mayor compromiso en senos costofrénicos. Focos de vidrio esmerilado bilateral escasos, el más evidente en la língula. No se observa focos de condensación. No se observan nódulos sospechosos. Granuloma calcificados bilaterales. Superficies pleurales y pericardio sin alteraciones. Corazón de tamaño normal. Calcificaciones coronarias. Grandes vasos mediastínicos de trayecto y calibre normales. Calcificaciones parietales aisladas de aorta descendente y abdominal. No se observan linfonodos mediastínicos aumentados de tamaño ni derrame pleural. Fractura por aplastamiento del cuerpo vertebral de L2. Fractura antigua no consolidada del 7mo arco costal posterior izquierdo. Foco de enostosis en la apófisis coracoides izquierda. Pequeña hernia hiatal por deslizamiento.
Impresión: Bronquiectasias cilíndricas bilaterales asociado a hallazgos de fibrosos del parénquima pulmonar. Los focos de vidrio esmerilado pueden estar en el contexto de cambios inflamatorios. Ateromatosis cálcica aorto-coronaria. Fractura por aplastamiento lumbar y fractura costal izquierda.